Tomografía computada de tórax
Hallazgos: Tubo traqueal bien posicionado. Tráquea y bronquios principales permeables. Pulmones poco insuflados, relleno alveolar parcial comprometiendo fundamentalmente las regiones perihiliares, y con franca disminución con respecto a tomografía previa. La imagen de bulla subpleural del LSI se ha desplazado a dorsal, y actualmente se encuentra ocupada de la mayor parte por contenido heterogéneo de alta densidad espontánea (60 UH) y con escasa burbujas de gas en su espesor. Derrame pleural bilateral de escasa cuantía, menor que en estudio previo. Cambios postquirúrgicos con clips en mediastino anterior, drenajes subxifoideos, y leve cantidad contenido hemático anterior a la aorta ascendente. Mínimo derrame pericárdico. Vías venosas izquierdas, con extremo en vena cava superior. Sonda enteral con su extremo distal dirigido al abdomen. Mínimo neumotórax derecho, no observo neumomediastino. Cerclaje de alambre del esternón, contiguo. Fragmentos congruentes.
Impresión diagnóstica: Bulla subpleural del LSI, que en este estudio se ve ocupada con contenido hemático. Disminución de los signos de edema pulmonar y del derrame pleural con respecto a estudio previo.